TC DE TÓRAX
HALLAZGOS: Traquea y bronquios permeables de calibre normal. No se observan focos de condensación ni nódulos pulmonares. Superficies pleurales normales. Grandes vasos de trayecto y calibre conservado. Corazón de tamaño normal. Linfonodos mediastínicos e hiliares sin alteraciones. No se observan adenopatías axilares.
IMPRESIÓN: Examen sin hallazgos significativos.